HALLAZGOS: Examen con artefacto de movimiento y buena opacificación de la arteria pulmonar hasta la ramas segmentaria proximales. No se observan defectos de llene en el árbol arterial pulmonar compatibles con trombos en los segmentos evaluables. Tronco de la arteria pulmonar de 27 mm de diámetro. Resto de los grandes vasos mediastínicos de trayecto y calibre normales. Cámaras cardiacas de tamaño conservado, con relación VD/VI < 1. Sin derrame pericardio. No se observan linfonodos mediastínicos aumentados de tamaño. Severo derrame pleural izquierdo y moderado a severo a derecha, sin signos de loculación, se asocian a atelectasia prácticamente completa del lóbulo inferior izquierdo y parcial del lóbulo inferior derecho. No identifico focos de condensación. Tráquea y bronquios fuente permeables. Pulmones adecuadamente insuflados, sin imágenes de condensación ni nódulos. Esqueleto torácico sin lesiones.
IMPRESIÓN: Sin evidencia de tromboembolismo pulmonar. Severo derrame pleural izquierdo moderado a derecha, se asocian atelectasias completo del LII y parcial del LID.